Informe de TC de tórax

Hallazgos:
Vía aérea central permeable. Estructuras vasculares mediastínicas de trayecto y calibre normales. Escasas placas calcificadas en las paredes aórticas. No se observa linfonodos mediastínicos aumentados de tamaño. Pequeño nódulo de 5 mm de diámetro en el segmento apical de lóbulo superior derecho (imagen 32). No se observa otros nódulos pulmonares medio de 5 mm. Corazón de tamaño normal. Pericardio fino. Espondilosis dorsal.

Impresión:
Pequeño nódulo pulmonar de naturaleza indeterminada.